TC de tórax

Hallazgos:
Completa oclusión del tronco venoso braquiocefálico derecho previo a la unión con el tronco venoso braquiocefálico izquierdo. Abundantes colaterales en la pared torácica derecha que drenan al sistema ácigos. El tronco venoso braquiocefálico izquierdo se observa permeable. Signos de edema en la pared torácica izquierda y extremidad superior de ese lado. Aorta de trayecto y calibre normales. Corazón de tamaño normal. Pericardio fino. Derrame pleural derecho de leve moderada cuantía. Tamaño mucosos en bronquios segmentarios del lóbulo inferior derecho. Foco de condensación periférico el segmento basal lateral de este lóbulo. . Tráquea y bronquios principales permeables.

Impresión:
Oclusión completa del tronco venoso braquiocefálico derecho en su extremo distal. Condensación segmentaria del lóbulo inferior derecho. Derrame pleural derecho de moderada cuantía.